Tomografía computada de tórax
Hallazgos: Árbol traqueo-bronquial principal permeable. Engrosamiento difuso de las paredes bronquiales, especialmente en el lóbulo inferior izquierdo. Pulmones sin imágenes de condensación ni nódulos. Patrón de atenuación en mosaico pulmonar bilateral, con áreas de atrapamiento aéreo bilaterales, que predominan en los lóbulos inferiores. Superficies pleurales y pericardio sin alteraciones. Corazón de tamaño normal. Grandes vasos mediastínicos de trayecto y calibre normales. Ateromatosis cálcica de la aorta. Arteria pulmonar mide 25 mm. No se observan linfonodos mediastínicos aumentados de tamaño. Esqueleto torácico sin lesiones de aspecto agresivo. Espondilosis dorsal.
Impresión diagnóstica: Hallazgos compatibles con bronquiolitis constrictiva. Ateromatosis aórtica.